Tomografía computada de tórax
Descripción de hallazgos: Árbol traqueo-bronquial principal permeable. Atelectasia basal posterior derecha además de otras atelectasias subsegmentarias bilaterales, sin imágenes de condensación ni nódulos. Derrame pleural basal derecho de baja densidad, de moderada cuantía. Pericardio sin alteraciones. Corazón de tamaño normal. Grandes vasos mediastínicos de trayecto y calibre normales, con algunas placas ateromatosas aórticas y de troncos supra-aórticos. No se observan linfonodos mediastínicos aumentados de tamaño. Fracturas de aspecto reciente en el arco anterior de la 9na costilla y arco posterior de la 10ma y 11va. Fracturas antiguas de la 3a y 4a costillas izquierdas.
Impresión diagnóstica: Derrame pleural derecho de moderada cuantía. Fracturas costales derechas recientes, en los sitios descritos. Fracturas antiguas costales izquierdas.